DESCRIPCIÓN DE HALLAZGOS:
Adecuada opacificación del tronco pulmonar Tronco pulmonar, sus ramas principales derecha e izquierda y sus ramas segmentarias se observan permeables, sin imágenes sugerentes de trombosis. El tronco pulmonar presenta un diámetro de 28 mm. Aorta permeable y de calibre conservado. Ateromatosis mixta aórtica y en el origen de los vasos supraaórticos. Corazón de tamaño conservado, con adecuada relación VD/VI. No se observa derrame pericárdico ni pleural. Vía aérea principal permeable. Múltiples focos redondeados predominantemente periféricos de vidrio esmerilado, algunos condensantes, localizados en todos los segmentos pulmonares, predominantemente posteriores y periféricos. Nódulo localizado en la cisura mayor, adyacente al hilio pulmonar izquierdo sugerente de linfonodo, de 11 mm (imagen 196) Otro nódulo subpleural de 8 mm en el segmento superior del lóbulo inferior izquierdo (imagen 235) también de aspecto benigno No se observa neumotórax Como hallazgo accidental, se observan múltiples lesiones quísticas que reemplazan casi por completo al parénquima renal, de hasta 70 mm. No se observan lesiones óseas traumáticas ni destructivas.

IMPRESIÓN:
Examen sin evidencia actual de tromboembolismo pulmonar Signos de neumonía multifocal con patron típico altamente sugerente de neumonía por SARS-Cov2